Tomografía computada de tórax

Hallazgos:
Se logra adecuado contraste a nivel de arteria pulmonar y ramas segmentarias. Se observan defectos de llene en arterias pulmonares segmentarias bilateral para el lóbulo superior derecho, superior izquierdo e inferior izquierdo, compatibles con trombos. Arteria pulmonar a nivel de la bifurcación de calibre normal. Diámetro tronco de la pulmonar de 24 mm. Calibre de aorta de diámetro normal. Calcificaciones parietales en arco aórtico. Cámaras cardiacas de tamaño normal, sin desviación de septo y con relación VD/VI menor a 1. Masa central en el LID de aspecto neoplásico con obstrucción completa del bronquio para este lóbulo y atelectasia completa con broncograma mucoso. La masa mide 7 x 6.5 cm aprox, cuyos límites son parcialmente definibles dado que en algunos cortes se confunden con la atelectasia del LID. Dicha masa es heterogénea, sólida y vascularizada. Derrame pleural derecho de densidad liquida (11 UH), sin engrosamientos nodulares. Se observan linfonodos mediastínicos aumentados de tamaño paratraqueales derechos e izquierdos, subcarinal de hasta 23 mm de diámetro, heterogéneos, algunos con centro hipodenso. Bronquiectasias en el LII, quísticas. Osteofitos en columna dorsal. Nódulo suprarrenal izquierdo de 18 mm, heterogéneo, con densidad de 38 UH con contraste, que puede corresponder a un implante secundario.

Impresión diagnóstica:
TEP bilateral, sin signos de sobrecarga de cavidades derechas. Masa sólida en el LID de aspecto neoplásico, con atelectasia completa del lóbulo inferior, de aspecto broncogénico. Adenopatías mediastínicas bilaterales. Leve derrame pleural derecho. Nódulo suprarrenal izquierdo. Aterosclerosis aórtica.